Informe de TC de tórax
Hallazgos: Tráquea y bronquios permeables y de calibre normal. Secreciones bronquiales izquierdas. Engrosamiento bronquial bilateral. Granuloma calcificado en el lóbulo superior izquierdo. Banda lineal de aspecto residual-cicatricial del lóbulo superior derecho y lóbulo medio. Pulmones hipoinsuflados. Placas de ateroma en la aorta y tronco supraaórticos. La aorta ascendente mide 30 mm. y la descendente 26 mm. El tronco de la arteria pulmonar principal mide 20 mm. Placas calcificadas en aorta y arterias coronarias. Gruesas calcificaciones en el anillo de la válvula aórtica. Corazón aumentado de tamaño a expensas de las cavidades izquierdas. Pericardio normal. Linfonodos mediastínicos sin alteraciones.
Impresión: Arterio-esclerosis aórtica y de arterias coronarias. Valvulopatía aórtica. Cardiomegalia.